Descripción de hallazgos: Leve tubo traqueal bien posicionado. Han disminuido la opacidades de relleno alveolar peribronquiales bilaterales. Se han agregado gruesas bandas atelectásicas en los lóbulos inferiores y condensación basal posterior izquierda. La lesión excavada del lóbulo superior izquierdo se observa de similar tamaño, actualmente con contenido líquido. Vía venosa en vena cava superior. Corazón y grandes vasos sin cambios. No se observan adenopatías mediastínicas o hiliares.